TC DE TÓRAX

DESCRIPCIÓN DE HALLAZGOS:
Examen limitado por artefactos de movimientos.. Tráquea y bronquios principales permeables, material espumoso ocupando parcialmente el lumen de la tráquea y ambos bronquios, y oclusión del bronquio lobar inferior derecho, con atelectasia de este lóbulo a distal. Engrosamiento difuso de las paredes bronquiales a nivel segmentario. Enfisema pulmonar moderado de predominio en lóbulos superiores. Extensas áreas de disminución de la densidad del parénquima pulmonar y menor densidad vascular en el parénquima, más evidente en lóbulo inferior izquierdo compatible con bronquiolitis obliterativa. Bulas subpleurales en ambos apices pulmonares. Aorta torácica tortuosa con calcificación parietal. Moderado a derecha leve a izquierda. Placas pleurales no calcificadas hacia medial en relación a ambos lóbulos superiores.

IMPRESIÓN DIAGNÓSTICA:
Derrame pleural bilateral, oclusión por material con aspecto mucoso del bronquio lobar inferior derecho, con atelectasia lobar asociada. Enfisema pulmonar, bronquiolitis obliterativa.